Informe de TC de tórax
Hallazgos: Ascenso gástrico posterior con esófago-gastro-anastomosis a nivel del tercio superior del tórax, con estómago ascendido distendido, sin engrosamientos parietales evidentes, a nivel distal se observa leve cantidad de líquido libre adyacente. Árbol traqueo-bronquial principal permeable. Opacidades parcheadas bilaterales, algunas en vidrio esmerilado, de predominio a izquierda, que no estaban presentes en estudio previo. Imagen nodular en el segmento basal medial derecho de 11 mm. Grandes vasos mediastínicos de calibre normal. Como variante anatómica se observa arteria subclavia derecha aberrante con trayecto retroesofágico. Adenopatía en relación al ascenso gástrico de 12 mm, y otra de 10 mm adyacentes, sin cambios significativos respecto a examen previo. Corazón de tamaño normal. Superficie pericárdica de aspecto conservado. Derrame pleural bilateral que se extienden a ambas cisuras mayores, de predominio a izquierda. Atelectasia pasiva en el lóbulo inferior izquierdo. Esqueleto torácico sin alteraciones. Nódulo hipodenso en el lóbulo tiroideo izquierdo de 9mm, sin cambios respecto a examen previo.
Impresión: Opacidades parcheadas bilaterales, algunas en vidrio esmerilado, de predominio a izquierda, de reciente aparición, de probable origen inflamatorio. Nódulo pulmonar basal derecho de naturaleza indeterminada. Derrame pleural bilateral mayor a izquierda. Ascenso gástrico posterior con esófago-gastro anastomosis, sin engrosamiento parietal evidente. Adenopatías en relación al ascenso gástrico, sin cambios respecto a exámenes previos.